Hallazgos:
Árbol traqueo-bronquial principal permeable. Pulmones sin imágenes de condensación ni nódulos sospechosos. Opacidades reticulares y en vidrio esmerilado de distribución periférica, asociado a bronquiectasias por tracción y escasa panalización. Enfisema paraseptal y centrolobulillar de predominio superior. Superficies pleurales sin alteraciones. Corazón aumentado de tamaño. Dilatación de ventrículo derecho, con relación VD/VI > 1. Mínimo derrame pericardico. Calcificaciones parietales aortica y coronarias. Se observan defectos de llene endovasculares en el árbol arterial pulmonar a nivel de arterias para el segmento apical, anterior y posterior del LSD; lóbulo medio; segmento superior, basal lateral y posterior del LID; segmento anterior y lingular del LSI; LII, compatibles con trombos. Tronco de la arteria pulmonar de 29 mm de diámetro. Dilatación de arterias bronquiales. Grandes vasos mediastínicos de calibre normales. No se observan linfonodos mediastínicos aumentados de tamaño. Esqueleto torácico sin lesiones.

Impresión:
Signos de tromboembolismo pulmonar bilateral multisegmentario, con signos de sobrecarga ventricular derecha. Enfisema asociado a enfermedad pulmonar intersticial con elementos de fibrosis. Ateromatosis aórtica y de arterias coronarias.